Descripción de hallazgos:
Árbol traqueo-bronquial principal permeable. No se observa imágenes de condensación. Escasas opacidades vidrio esmerilado en el segmento basal posterior del lóbulo inferior derecho inespecificas. No se observan nódulos pulmonares sospechosos. Superficies pleurales y pericardio sin alteraciones. Corazón de tamaño normal. Grandes vasos mediastínicos de trayecto y calibre normales. No se observan linfonodos mediastínicos o hiliares aumentados de tamaño. La arteria pulmonar izquierda a nivel hiliar es prominente y levemente asimétrica con el lado contralateral, sin embargo no se identifican masas o hallazgos sugerentes de la presencia de adenopatías. A este nivel de corte tampoco se observan focos de condensación o nódulos en el parénquima. Esqueleto torácico sin lesiones traumáticas ni destructivas. Pequeño nódulo tiroideo en el lóbulo izquierdo de 10 mm. Imagen hipodensa hepática de 12 mm, de aspecto quística. Calcificaciones esplénicas inespecíficas.

Impresión:
Asimetría hiliar de aspecto no patológico. Pequeño nódulo tiroideo izquierdo